Tomografía computada de tórax
Hallazgos: Examen técnicamente adecuado, con buena opacificación de la arteria pulmonar y sus ramas. Defecto de llene intraluminal en la arteria pulmonar derecha y en sus ramas principales para los lóbulos superior, medio e inferior. Defecto de llene intraluminal en la arteria pulmonar izquierda y en sus ramas principales para los lóbulos superior e inferior. Tronco de la arteria pulmonar de 35 mm de diámetro. Relación VD/VI < 1. Grandes vasos mediastínicos sin alteraciones. Calcificaciones parietales aórticas. No se observan linfonodos mediastínicos aumentados de tamaño. Corazón aumentado de tamaño. Superficies pleurales y pericardio sin alteraciones. Árbol traqueo-bronquial principal permeable. Pulmones hipoinsuflados. No se observa categóricos focos de condensación. Esqueleto torácico sin lesiones.
Impresión: Tromboembolismo pulmonar bilateral, con algunos signos de hipertensión pulmonar.